Tomografía computada de tórax

Descripción de hallazgos:
Árbol traqueo-bronquial principal permeable. No se observa imágenes de condensación. Opacidad focal en vidrio esmerilado en el segmento superior del lóbulo inferior izquierdo asociado a numerosos nódulos centrolobulillares con morfología de árbol en brote en el resto de los lóbulos, más destacado en el pulmón izquierdo. Superficies pleurales y pericardio sin alteraciones. Corazón de tamaño normal. Grandes vasos mediastínicos de trayecto y calibre normales. Placas de ateroma parcialmente calcificados en el arco aórtico, en la aorta descendente y en las arterias coronarias. No se observan linfonodos mediastínicos aumentados de tamaño. Esqueleto torácico sin lesiones agresivas. Espondilosis multisegmentaria.

Impresión diagnóstica:
Opacidad focal en vidrio esmerilado en el lóbulo inferior izquierdo y numerosos nódulos centrolobulillares compatibles con un compromiso infeccioso.